Descripción de hallazgos: Válvula aórtica de morfología tricúspide. Normal origen de los vasos coronarios, observándose permeables y sin placas obstructivas en sus segmentos proximales evaluables. Leve dilatación de la porción sinusal de la raíz aórtica, que alcanza un diámetro máximo de 42 mm y no ha variado significativamente respecto a estudio previo. Resto de los segmentos de la aorta torácica de calibre dentro de límites normales. En particular no se observa hematoma intramural ni flap de disección. Finas placas de ateroma parcialmente calcificadas en arco distal y aorta descendente proximal. Troncos supraaórticos de origen convencional, permeables y de calibre conservado. Tronco celíaco, arteria mesentérica superior y arterias renales permeables en su origen. Medidas de la aorta (estudio gatillado): Segmento Actual (mm) Previo 2016 (mm) Anillo valvular aórtico 30,8 x 21,3 30 x 21 Porción sinusal 42 x 38,5 x 38,5 41 x 40 x 35 Unión sino-tubular 33,5 x 34 36 x 35 Aorta ascendente proximal 37 x 37 37 x 38 Aorta ascendente distal 33 x 32 30 x 31 Arco aórtico transverso 35 x 31,5 37 x 31 Arco aórtico distal 30,5 x 30 30 x 28 Istmo 25 x 25 26 x 27 Aorta descendente 26 x 28 26 x 24 Aorta infradiafragmática 29 x 28 28 x 27 Aorta nivel tronco celíaco 26 x 26 26 x 26 Aorta nivel arteria mesentérica superior 23 x 23 24 x 22 Aorta nivel arterias renales 17 x18 20 x 17 Aorta infrarrenal 17 x 18 18 x 17 Tronco de la arteria pulmonar de 23 mm de diámetro. Corazón de tamaño normal. Pericardio fino, sin derrame. Linfonodos mediastínicos de tamaño normal. Superficies pleurales sin alteraciones. Árbol traqueo-bronquial principal permeable. Pulmones sin imágenes de condensación ni nódulos mayores de 4 mm Cambios degenerativos en columna dorsal y foco de enostosis en un cuerpo vertebral dorsal medio. Calcificaciones esplénicas.
Impresión: Dilatación de la porción sinusal de la raíz aórtica, que no ha variado significativamente al comparar con estudios del 2016. Ateromatosis aórtica.